Informe de TC de tórax

Hallazgos:
Árbol tráqueo-bronquial principal permeable. No se observan imágenes de condensación parenquimatosa. Se observan pequeños nódulos pulmonares bilaterales especialmente a derecha, el mayor de ellos mide 6mm de diámetro mayor. Superficies pleurales y pericardio sin alteraciones. Corazón de tamaño normal. Grandes vasos mediastínicos de trayecto y calibre normales. No se observan linfonodos mediastínicos aumentados de tamaño. Esqueleto torácico sin lesiones traumáticas ni infiltrativas evidentes.

Impresión diagnóstica:
Pequeños nódulos pulmonares bilaterales, de aspecto indeterminado.